Tomografía computada de tórax
Hallazgos: Tráquea y bronquios principales permeables. Atelectasias subsegmentarias lineales en lóbulos inferiores y língula. También se aprecia tenue retículo subpleural posterior que impresiona corresponder a fenómeno hipoventilatorio. No se aprecia imagen de condensación ni nódulos sospechosos. Superficies pleurales sin alteraciones. Corazón aumentado de tamaño. Pequeña cantidad de líquido pericárdico. Grandes vasos mediastínicos de trayecto y calibre conservado. Ateromatosis calcificada aórtica. Adenopatía subcarinal de 14 mm. No se observan otros linfonodos mediastínicos aumentados de tamaño. Esqueleto torácico sin lesiones traumáticas ni destructivas evidentes.
Impresión diagnóstica: Atelectasias subsegmentarias bilaterales. Corazón aumentado de tamaño. Ateromatosis aórtica. Adenopatía subcarinal, inespecífica.